TC de tórax

Hallazgos:
Examen técnicamente adecuado, con buena opacificación de la arteria pulmonar y sus ramas. No se observa defectos de llene sugerentes de trombos. Tronco de la arteria pulmonar mide 30 mm. Aorta de calibre conservado. Troncos supraaórticos permeables, origen común de tronco braquiocefálico derecho y ACC izquierda como variante. Dilatación de la AI y VI, relación VD/VI < a 1. Reflujo del contraste a venas hepáticas. Leve derrame pericárdico. Adenopatías paratraqueales derechas de hasta 11 mm. Moderado derrame pleural bilateral, mayor a derecha. Vía aérea central permable. Engrosamiento septal liso difuso y del intersticio peribronquial. Opacidades en vidrio esmerilado y focos de condensación de predominio peribroncovascular en lóbulos inferiores y LM. Atelectasias subsegmentarias en lóbulos inferiores, LM y língula. No se observa lesiones óseas de aspecto agresivo.

Impresión:
Sin evidencia de tromboembolismo pulmonar. Signos de sobrecarga izquierda con dilatación atrio-ventricular, asociados a edema pulmonar y moderado derrame pleural bilateral. Leve dilatación del tronco de la arteria pulmonar. Leve derrame pericárdico.